TC de tórax
Descripción de hallazgos: Árbol tráqueo-bronquial principal permeable. No se observan imágenes de condensación ni nódulos mayores de 3 mm. Finas opacidades basales izquierdas, de aspecto residual. Grandes vasos mediastínicos de calibre y trayecto normal. Corazón de tamaño normal. Pericardio y superficies pleurales sin alteraciones. No se observan linfonodos mediastínicos mayores de 10 mm. Densidades lineales en la base pulmonar izquierda, de aspecto residual. Esqueleto torácico sin lesiones traumáticas ni destructivas evidentes.
Impresión: Examen sin hallazgos patológicos de relevancia.